Hallazgos: La dilatación de la aorta ascendente que se controla, no muestra cambios significativos ni signos de complicación actual. Válvula aórtica tricúspide de velos finos no calcificados con apertura sistólica normal. Las medidas actuales de la aorta son las siguientes: Anillo valvular: 31 mm. Región sinusal: 52 mm. Unión seno tubular: 39 mm. Región tubular de aorta ascendente: 46 mm. Aorta ascendente distal: 39 mm. Arco aórtico transverso: 39 mm. Istmo: 35 mm. Aorta descendente: 28 mm. Aorta infradiafragmática: 29 mm. Aorta a la altura del tronco celíaco: 26 mm. Aorta a la altura de la arteria mesentérica superior: 25 mm. Aorta a la altura de las arterias renales: 23 mm. Aorta infrarrenal: 20 mm. Se identifica ateromatosis parcialmente calcificada del arco aórtico, de la aorta descendente, de las arterias coronarias y del origen de los troncos supraaórticos. En particular se identifica una placa hipodensa, de superficie algo irregular, en el origen de la arteria subclavia izquierda, que no determina estenosis significativa. El tronco de la arteria pulmonar mantiene normal calibre, mide 29 mm. Corazón de tamaño normal. No se observan linfonodos mediastínicos aumentados de tamaño. Vía aérea central permeable. Parénquima pulmonar sin focos de condensación o nódulos sospechosos. No se observa derrame pleural. Esqueleto torácico sin lesiones agresivas. Espondilosis dorsal.
Impresión: Estabilidad de la dilatación de la raíz y aorta ascendente que se controla. Ateromatosis aórtica, coronaria y de vasos supraaórticos.